Descripción de hallazgos:
Árbol traqueo-bronquial principal permeable. No se observan imágenes de condensación. Nódulos pulmonares sólidos bilaterales, la mayoría poligonales y de distribución subpleural y pericisural, todos menores a 6 mm y sin cambios respecto estudio previo. Superficies pleurales y pericardio sin alteraciones. Corazón de tamaño normal. Calcificaciones coronarias. Pericardio fino. Grandes vasos mediastínicos de trayecto y calibre normales. Ateromatosis parcialmente calcificada en la pared de la aorta y en el origen de la arteria subclavia izquierda. No se observan linfonodos mediastínicos aumentados de tamaño. Pequeña hernia hiatal por deslizamiento. Tiroides aumentada de tamaño, con nódulos hipodensos bilaterales de hasta 12 mm. Esqueleto torácico sin lesiones de aspecto agresivo.

Impresión:
Nódulos pulmonares bilaterales estables, de aspecto benigno (Lung RADS-2). Ateromatosis aortocoronaria y supraaórtica. Hernia hiatal. Bocio multinodular.